Informe de TC de tórax

Descripción de hallazgos:
Examen técnicamente adecuado, con buena opacificación de la arteria pulmonar y sus ramas. No se observan defectos de llene en el árbol arterial pulmonar compatibles con trombos. Tronco de la arteria pulmonar de 33 mm de diámetro. Cámaras cardiacas de tamaño conservado, con relación VD/VI < 1. No se observan linfonodos mediastínicos aumentados de tamaño. Grandes vasos mediastínicos sin alteraciones. Pericardio sin alteraciones. Tráquea permeable. Tubo de traqueostomía a 48 mm de la carina. Foco de condensación y bandas atelectásicas en lóbulo inferior izquierdo y língula, similares a examen previo. Pequeño foco de condensación periférico en el vértice del lóbulo superior izquierdo, sin cambios significativos. Ha aparecido derrame pleural izquierdo leve-moderado con componente intercisural asociado a atelectasia pasiva de los segmentos basales con respeto del segmento basal superior. No se observa engrosamiento ni realce pleural con el medio contraste. Sonda transesofágica avanzada hasta estómago. Catéter venoso yugular derecho con su extremo distal en unión cavo auricular . Línea venosa yugular izquierda con su extremo distal en vena cava superior. Resto del examen sin cambios.

Impresión:
Examen sin evidencias de tromboembolismo pulmonar. Hallazgos compatibles con neumonía multifocal. Derrame pleural bilateral, leve - moderado cuantía a derecha con componente intercisural asociado a atelectasias pasivas basales y leve a izquierda con signos de una pequeña loculación basal.